TC de tórax
Hallazgos: Los pequeños nódulos pulmonares del segmento lateral del lóbulo medio, superior del lóbulo inferior derecho y ápico posterior del lóbulo superior izquierdo no presentan cambios de tamaño . No han aparecido otros nódulos. No se observa derrame pleural. Grandes vasos mediastínicos de configuración y calibre conservado. Catéter de quimioterapia con extremo en vena cava superior. No se observan linfonodos hiliares ni mediastínicos aumentados de tamaño. Acumulos de secreciones en la pared posterior de ambos bronquios fuentes. Corazón de tamaño normal.
Impresión diagnóstica: Pequeños nódulos pulmonares sin cambios al comparar con examen del 21.04.2009.